Tomografía computada de tórax

Hallazgos:
Árbol traqueo-bronquial principal permeable, con secreciones traqueales en tercio superior. Tubo traqueal con extremo distal en bronquio derecho, 18 mm bajo la carina. Condensación-atelectasia casi completa del LID y de segmentos basales posterior y lateral del LII. No se observa nódulos sospechosos. Superficies pleurales y pericardio sin alteraciones. Leve derrame pleural bilateral. Corazón de tamaño normal. Grandes vasos mediastínicos de trayecto y calibre normales. No se observa adenopatías mediastínicas. Esqueleto torácico sin lesiones traumáticas ni infiltrativas evidentes. Catéter venoso yugular izquierdo con extremo insinuado en aurícula derecha. Sonda enteral con extremo en primera porción duodenal.

Impresión:
Tubo traqueal en posición baja (bronquio fuente derecho). Condensación-atelectasia bibasal. Leve derrame pleural bilateral.